TC de tórax

Descripción de hallazgos:
Árbol tráqueo-bronquial principal permeable. No se identifica focos de condensación. No se observa nódulos mayores a 4 mm. No se observa derrame pleural. Corazón de tamaño normal. Pericardio sin alteraciones. Grandes vasos mediastínicos de trayecto y calibre conservados. Ateromatosis cálcica en cayado aórtico y vasos supraaórticos. No se observa adenopatías mediastínicas. No se observa lesiones traumáticas ni destructivas en esqueleto torácico. Hemangioma vertebral de T5. Tiroides con múltiples nódulos hipodensos bilaterales. Severa dilatación de la vía biliar intrahepática, con sobredistensión de la porción valorable de la vesícula, concordante con diagnóstico de referencia. Signos de trombosis la rama derecha de la vena porta, con presencia de circulación colateral porto - sistémica en el hemiabdomen superior.

Impresión diagnóstica:
Examen sin evidencias de diseminación torácica de primario conocido. Ateromatosis aórtica, coronaria y de vasos supraaórticos. Nódulos tiroideos.